Informe de TC de tórax

Hallazgos:
Tráquea y bronquios permeables. Signos de linfangitis carcinomatos caracterizada por el engrosamiento de septos interlobulillares bilateral, mayor en el pulmón derecho asociado a la presencia de numerosos nódulos de distintos tamaños, de contorno lobulados o espiculados, que varían entre 5 y 29 mm, también en mayor número en el pulmón derecho. Imagen de partes blandas que rodea las estructuras broncovasculares en la región hiliar derecha y se extiende por los bronquios segmentarios, lo que es más destacado en el LM y lóbulo inferior. No se observa derrame pleural. Grandes vasos del mediastino de gradiente calibre conservado. Placas de calcio en la pared aórtica. Corazón de tamaño normal. No se observan linfoma no filiares mediastínicos aumentados de tamaño. No se identifican lesiones óseas.

Impresión diagnóstica:
Imagen de partes blandas de la región hiliar derecha aspecto infiltrativo - Neoplásico. Metástasis pulmonares. Linfangitis carcinomatosa bilateral.